Tomografía computada de tórax
Hallazgos: Árbol tráqueo-bronquial principal de calibre normal y permeable. En los segmentos basales, pricipalmente el posterior, del LII, existen múltiples dilataciones bronquiales saculares y cilindricas, con un pequeño bronquiolito de 2 mm. Las arterias bronquiales izquierdas se ven prominentes, pero sin extravasación activa del medio de contraste al árbol bronquial. En el segmento medial del lóbulo medio, se observa pequeña condensación parenquimatosa con broncograma aereo y broquioloectasias No hay derrame pleural ni neumotórax. Aorta toráxica, troncos arteriales supra aorticos y arteria pulmonar de calibre normales y permeables. Corazón de tamaño normal, sin derrame pericardico. No se observa linfonodos mediastínicos mayores a 10 mm.
Impresión: Bronquiectasias saculares y cilindricas basales izquierdas, asociadas a dilatación de arterias bronquiales ipsilaterales, pero sin signos actuales de sangramiento activo. Foco de condensación en lóbulo medio asoicado a bronquiloectasias.